TC de tórax
Hallazgos: Árbol tráqueo-bronquial principal permeable. Pulmones bien insuflados, sin imágenes de condensación ni nódulos sospechosos. Grandes vasos mediastínicos de trayecto y calibre normal. No se observa linfonodos mediastínicos aumentados de tamaño. No se observa derrame pleural ni pericárdico. Corazón de tamaño normal. No se identifican lesiones óseas destructivas en el esqueleto torácico.
Impresión: Examen sin evidencias de diseminación torácica.